Informe de TC de tórax

Antecedentes:
Observación tromboembolismo pulmonar. Sospecha quiste pericárdico.

Descripción de hallazgos:
Adecuada opacificación de la arteria pulmonar y sus ramas principales, no identificando defectos de llene compatibles con tromboembolismo pulmonar. Corazón de tamaño normal, con adecuada relación de las cámaras ventriculares. No se aprecia derrame pericárdico. Contactando al pericardio hacia su aspecto antero lateral derecho, se identifica una lesión redondeada de 28 x 20mm, de bordes definidos, con densidad líquida y que no presenta realce precoz en este estudio de arterias pulmonares. Grandes vasos mediastínicos de calibre y trayecto normales. Tronco de la arteria pulmonar de 27 mm. Vía aérea central principal permeable. Leve engrosamiento bronquial. Pulmones parcialmente insuflados, con algunas áreas de menor atenuación del parénquima pulmonar. No se aprecian imágenes de condensación ni nódulos sospechosos. Opacidades nodulares subpleurales y poligonales de hasta 4mm en lóbulos inferiores, que pueden corresponder a linfonodos intrapulmonares. Nódulo parcialmente calcificado en lóbulo inferior derecho, benigno. Bandas parenquimatosas en ambos lóbulos superiores y lóbulo medio, de aspecto atelectásico. Superficies pleurales sin alteraciones. Linfonodos mediastínicos menores de 10 mm. Esqueleto torácico sin lesiones agresivas evidentes.

Impresión:
Estudio sin evidencia de tromboembolismo pulmonar. Lesión epipericárdica de aspecto quístico y sin signos de agresividad. Como primera posibilidad considerar quiste pericárdico. Áreas de menor atenuación del parénquima pulmonar, que sugieren atrapamiento aéreo.